Tomografía computada de tórax
Hallazgos: Examen técnicamente limitado por artefactos de movimiento respiratorio y tomado en espiración. Árbol traqueo-bronquial principal permeable. Extensas opacidades de relleno alveolar parcheadas y confluentes en los segmentos apicoposterior y linguares del lóbulo superior izquierdo y en casi todo el lóbulo inferior del pulmón izquierdo. Nódulo pulmonar calcificado en el lóbulo inferior derecho. Superficies pleurales y pericardio sin alteraciones. Corazón de tamaño normal. Calcificación en el anillo mitral. Grandes vasos mediastínicos de trayecto y calibre normales. Ateromatosis del cayado y aorta descendente. No se observa linfonodos mediastínicos aumentados de tamaño. Esqueleto torácico sin lesiones traumáticas ni infiltrativas evidentes. Espondilosis dorsal multisegmentaria.
Impresión: Neumonia multifocal del pulmón izquierdo. Ateromatosis aortica.